INFORME DE TC DE TÓRAX

DESCRIPCIÓN DE HALLAZGOS:
Tráquea y bronquios principales permeables. Leve engrosamiento septal bilateral, mayor a derecha, reflejando congestión pulmonar. Foco de condensación del segmento posterior del lóbulo superior derecho, cavitado, mide 45 x 33 mm. Atelectasia segmentaria basal anterior, basal medial y basal posterior del lóbulo inferior derecho y del segmento medial del lóbulo medio. Además se observan atelectasias subsegmentarias bilaterales. Áreas focales de vidrio esmerilado en forma bilateral, mayores a izquierda. A derecha poseen conformación nodular. Leve derrame pleural a derecha, con signos de loculación y pequeñas tabiques asociado a neumotórax leve. Mínimo derrame pericárdico. Corazón de tamaño normal. Grandes vasos mediastínicos de trayecto y calibre normales. No se observan linfonodos mediastínicos ni hiliares mayores de 10 mm. Leve acuñamiento anterior de un cuerpo vertebral dorsal medio, de aspecto degenerativo. No se identifican lesiones óseas de aspecto agresivo. En imágenes visibles del abdomen superior se observaba colecistolitiasis

IMPRESIÓN:
Foco de condensación del segmento posterior del lóbulo superior derecho, cavitado. Una lesión neoplasica subyacente no puede ser descartada. Focos bilaterales de vidrio esmerilado en ambos campos pulmonares, de aspecto inflamatorio - Infeccioso. Signos de congestión pulmonar. Leve hidroneumotórax derecho, con tabiques y signos de loculación. Atelectasias segmentarias del lóbulo inferior derecho y lóbulo medio. Mínimo derrame pericárdico. Leve acuñamiento anterior de un cuerpo vertebral dorsal, de aspecto degenerativo. Colecistolitiasis.